Tomografía computada de tórax
Hallazgos: Traquea y bronquios permeables, de calibre conservado. Enfisema pulmonar de predominio centrolobulillar. No grasa opacidades nodulares de predominio en lóbulos superiores, con atenuación en vidrio esmerilado. En el LSI persiste un nódulo bilobulado de 12 mm adyacente a la cisura mayor, que se asocia a retracción de esta, dilatación bronquial y ocupación por secreciones. No se observan otros nódulos. Bandas atelectásicas subsegmentarias basales. Superficies pleurales normales, sin derrame. La aorta ascendente se observa levemente dilatada, mide en 40 mm. Placas de ateroma en la pared aórtica. Leve dilatación sacular en el cayado de la aorta, mide 37 mm a este nivel. Linfonodos hiliares y mediastínicos de tamaño conservado. Engrosamiento moderado nodular de la glándula suprarrenal izquierda, y menor en el lado derecho. No se observan lesiones óseas destructivas.
Impresión: Nódulo pulmonar izquierdo, sospechoso de una lesión neoplásica, sin cambios al comparar con estudio anterior. Enfisema pulmonar. Signos de enfermedad bronquiolar asociada a tabaco (bronquiolitis respiratoria). Engrosamiento nodular de las glándulas suprarrenales compatibles con adenomas. Aterosclerosis aórtica y coronaria.